Informe de TC de tórax

Hallazgos:
Vía aérea central permeable. No se observa focos de condensación. Retículo subpleural del segmento lateral del lóbulo medio asociado a pequeñas bronquiectasias por tracción, similar a estudio previo. Se observa retículo subpleural en el aspecto posterior de ambas bases, de predominio a derecha, que revierte parcialmente en la adquisición en prono y que impresiona de mayor cuantía respecto a estudio previo. No se observa nódulos sospechosos. No se identifica derrame pleural ni pericárdico. Corazón de tamaño normal. Tenues calcificaciones en las arterias coronarias. Grandes vasos mediastínicos de trayecto calibre habituales. Placas calcificadas parietales aórticas. No se observa adenopatías mediastínicas, hiliares ni axilares. No se observa lesiones óseas ni infiltrativas. Marcada espondilosis dorsal con formación de puentes óseos.

Impresión:
Sin evidencia diseminación torácica. Signos de fibrosis pulmonar inicial, de leve mayor cuantía en los lóbulos inferiores. Ateromatosis aortocoronaria.